Descripción de hallazgos: Se obtiene contraste adecuado de la arteria pulmonar y sus ramas. Defecto de llene en rama arterial segmentaria del lóbulo superior derecho, lóbulo inferior derecho y língula. Tronco de la arteria pulmonar de calibre normal. Cámaras cardiacas de tamaño normal. Relación VD/VI menor de 1. No se observa foco de condensación. Bandas atelectásicas en los lóbulos inferiores. No se observa derrame pleural.